Hallazgos: Sobreinfección bacteriana versus neumonía organizada, Covid positivo. Hallazgos. Vía aérea principal permeable. Focos de vidrio esmerilado redondeados peribroncovasculares y predominantemente periféricos asociados a engrosamiento septal, dando un patrón "en empedrado", ubicados en los segmentos basales medial, lateral y posterior del lóbulo inferior derecho, acompañados de pequeños focos de condensación peribroncovasculares en la periferia de los segmentos basales posterior y lateral del mismo lóbulo. No se observa derrame pleural ni neumotórax. Grandes vasos mediastínicos de calibre normal. Corazón de tamaño normal, no se observa derrame pericárdico. No se identificaron adenopatías. Sin lesiones óseas de carácter agresivo.
Impresión: Neumonía del lóbulo inferior derecho, patrón inespecífico para Covid 19.